TC de tórax
Descripción de hallazgos: Vía aérea principal permeable. Tubo traqueal con extremo a 39 mm de la carina. No se observa focos de condensación. Atelectasias segmentarias bibasales. No se observa derrame pleural ni pericárdico. Grandes vasos mediastínicos de calibre normal. Corazón de tamaño normal. Calcificaciones en arterias coronarias. Calcificación pericárdica anterior derecha. No se observaron adenopatías. Pequeños linfonodos hiliares derechos calcificados. Sonda enteral avanzada a estómago. Catéter yugular derecho con extremo distal en vena cava superior. Sin lesiones óseas de carácter destructivo. Sobredistensión vesicular. Imagen nodular hipodensa de 8 mm en la cola pancreática, parcialmente visualizable en este estudio.